HALLAZGOS:
Árbol traqueo bronquial principal permeable. Pulmones sin focos de condensación. No se observa nódulos pulmonares de aspecto sospechoso. Pequeño nódulo poligonal de 6 mm en segmento basal lateral del lóbulo inferior izquierdo que puede corresponder a linfonodo intrapulmonar. Aislados cambios fibróticos pulmonares basales derechos en relación a osteofito prominente. No se observa derrame pleural. Superficies pleurales y pericardio sin lesiones. Corazón de tamaño normal. Grandes vasos mediastínicos son de trayecto y calibre conservado. Linfonodos mediastínicos de tamaño normal. No se observa lesiones traumáticas ni infiltrativas en esqueleto torácico. Cambios degenerativos glenohumerales mayor a derecha. Pequeños nódulos hipodensos tiroideos derechos.

IMPRESIÓN DIAGNÓSTICA:
Pequeños nódulos tiroideos.